Informe de TC de tórax

Hallazgos:
Tráquea y bronquios principales permeables. Disminución de volumen del pulmón izquierdo con extensas bronquiectasias quísticas y varicosas, preferentemente centrales, con ocupación y algunas con engrosamiento de su pared. No se observa la arteria para el lóbulo inferior izquierdo y la arteria para el lóbulo superior está disminuida significativamente de calibre. Importante desarrollo de circulación colateral a través de arterias bronquiales que se observan con importante dilatación y arterias de la pared torácica. En la región inferior se observa dilatación de la arteria diafragmática. El pulmón derecho hiperinsuflado de forma compensatoria. Presenta bandas de las parenquimatosas periféricas en el lóbulo medio y un foco de ocupación del espacio aéreo en el lóbulo superior con dilatación bronquial en su espesor de aspecto fibroso. No se identifican nódulos sospechosos. No se observa derrame pleural. Aorta torácica trayecto y calibre normal. Dilatación del tronco de la arteria pulmonar, mide 32 mm. Dilatación de arterias segmentarias Corazón de tamaño normal. Linfonodos hiliares y mediastínicos de tamaño normal. No se observan lesiones óseas de aspecto agresivo. Cambios quirúrgicos en la mama y región axilar derecha.

Impresión:
Atelectasia y bronquiectasias en el pulmón izquierdo de aspecto secuelar con leves cambios inflamatorios. Obliteración de la arteria para el lóbulo inferior izquierdo e importante estenosis de la arteria del lóbulo superior. Dilatación compensatoria de arterias bronquiales y de la pared torácica izquierda. Dilatación de la circulación pulmonar compatible con hipertensión pulmonar. Secuelas actínicas periféricas en el pulmón derecho.